Informe de TC de tórax
Descripción de hallazgos: Árbol tráqueo bronquial permeable. Pulmones sin imágenes de condensación, ni nódulos sospechosos. Pequeño quiste subpleural derecho de 12 mm, sin cambios respecto a examen previo. Grandes vasos mediastínicos de trayecto y calibre normal. No se observa derrame pleural. No se observan linfonodos aumentados de tamaño. Corazón de tamaño normal. Nódulo tiroideo izquierdo de 27 mm.
Impresión: Examen sin hallazgos sospechosos de diseminación secundaria en el tórax. Nódulo tiroideo izquierdo, sin variaciones respecto a examen previo.